DESCRIPCIÓN DE HALLAZGOS: Árbol traqueo- bronquial principal permeable. Nódulos pulmonares de 4 mm en el lóbulo medio (imagen 188), y de 3 mm en segmento basal posterior y anteromedial del lóbulo inferior izquierdo (imagen 175 y 182), estables. No han aparecido nuevos nódulos. Superficies pleurales y pericardio sin alteraciones. Corazón de tamaño normal. Grandes vasos mediastínicos de trayecto y calibre normales. Reservorio quimioterapia la región pectoral derecha con extremo distal en vena cava superior. No se observa linfonodos mediastínicos aumentados de tamaño. Esqueleto torácico sin lesiones traumáticas ni destructivas.
IMPRESIÓN: Nódulos pulmonares bilaterales de naturaleza indeterminada, estables.